Hallazgos: Aorta torácica de calibre y trayecto conservados en todos sus segmentos, sin flap de disección ni signos sugerentes de hematoma intramural. leve ateromatosis cálcica marginal aórtica y de vasos supraaórticos. Tronco de la arteria pulmonar de 29 mm de diámetro. Corazón de tamaño normal. Linfonodos mediastínicos de tamaño normal. No se observa derrame pleural ni pericárdico. Árbol traqueo-bronquial principal permeable. No se identifican focos de condensación. En el segmento basal posterior del lóbulo inferior derecho se identifica un nódulo subpleural de 7 mm (imagen 171). También se identifican dos nódulos cisurales derechos, de forma poligonal, el de mayor tamaño mide 5 mm (imagen 127), sugerentes de linfonodos intrapulmonares. Esqueleto torácico sin lesiones. Nódulo tiroideo izquierdo, de 9 mm.
Impresión: Mínima ateromatosis aórtica y de vasos supraaórticos. Nódulo subpleural derecho, inespecífico. Nódulo tiroideo izquierdo.